Hallazgos:
Vía aérea principal permeable. No se observa focos de condensación. Nódulo pulmonar subsólido "en el halo reverso" en el segmento anterior del lóbulo superior izquierdo (imagen 43) de 7 mm. No se observa derrame pleural. Grandes vasos mediastínicos permeables y de calibre normal. Corazón de tamaño normal. No se observa derrame pericárdico. Linfonodos mediastínicos de tamaño normal. No se observa adenopatías hiliares ni axilares. Linfonodo calcificado axilar izquierdo. Pequeño nódulo hipodenso de 3 mm en el lóbulo tiroideo derecho. Esqueleto torácico sin lesiones destructivas.

Impresión:
Nódulo pulmonar subsólido en el lóbulo superior izquierdo de naturaleza indeterminada. Controlar en 3 meses.